Informe de TC de tórax
Hallazgos: Árbol traqueo-bronquial principal permeable. Enfisema centroacinar moderado. Fino retículo periférico y vidrio esmerilado con gradiente ápico - basal, sin bronquiectasias por tracción ni panalización. Osificaciones dendritiformes bibasales, mayores a izquierda. Material de sutura en el pulmón derecho. No se observa imágenes de condensación. Nódulo pulmonar sólido de 7 mm en el segmento superior del lóbulo inferior izquierdo (imagen 181). No se observa a micronódulos. Corazón de tamaño conservado. Pericardio sin alteraciones. Grandes vasos mediastínicos de trayecto y calibre conservado. Calcificaciones parietales aórticas. No se observa linfonodos mediastínicos aumentado de tamaño. El cuerpo vertebral de T11 corresponde a una morfología parcial de vertebra en mariposa en su aspecto posterior. Sin lesiones óseas de aspecto agresivo.
Impresión: Enfermedad pulmonar intersticial con patrón indeterminado para UIP. Enfisema pulmonar. Nódulo pulmonar en lóbulo inferior izquierdo, de naturaleza indeterminada, se sugiere controlar en 6 a 12 meses. Ateromatosis aórtica.